Hallazgos:
Árbol traqueo-bronquial principal permeable. No se observan imágnes de condensación. Nódulo sólido subpleural de 5 mm en el segmento basal lateral del lóbulo inferior izquierdo. Masa mediastínica anterior y superior, heterogénea con áreas hipodensas, que circunda la aorta ascendente y arco aórtico sin producir estenosis, esta mide 64 x 60 x 67 mm en los diámetros transverso, anteroposterior y cefalocaudal respectivamente. La vena braquiocefálica izquierda al contactar la masa, se ocluye casi completamente, redistribuyendo su flujo por vena hemiácigos accesoria hacia distal. Asimismo se observa trombosis parcial de la vena cava superior la que se continúa hacia proximal con trombosis completa de la vena braquiocefálica derecha, segmentos evaluables de la vena yugular interna y vena subclavia. La vena ácigos se encuentra permeable y desemboca normalmente en la vena cava superior. El resto de los grandes vasos mediastínicos presentan calibre y trayecto conservados. Circulación colateral mediastínica y de pared torácica. Adenopatías pretraqueales de hasta 15 mm. Superficies pleurales y pericardio sin alteraciones. Corazón de tamaño normal. Esqueleto torácico con multiples lesiones hipodensas de hasta 6 mm. Expansor mamario con reservorio en región pectoral derecha.

Impresión diagnóstica:
Masa del mediastino anterior superior concordante con antecedente de linfoma; que produce oclusión de la vena cava superior y troncos venosos braquiocefálicos. Trombosis de la vena yugular interna derecha. Adenopatías mediastínicas. Nódulo pulmonar izquierdo, inespecífico. Lesiones hipodensas del esqueleto axial que impresiona corresponder a un compromiso secundario.